Informe de TC de tórax
Hallazgos: Tráquea y bronquios principales permeables. Han desaparecido los focos de condensación descritos en tomografía previa, existiendo permeabilidad del lado peribroncovascular en el LSD y lóbulos inferiores. Pequeñas atelectasias basales a derecha. Pequeño nódulo de 2 mm en el segmento lateral del LM (imagen 100). No se observa nódulos pulmonares mayores de 4 mm. Pleuras normales, actualmente sin derrame. Corazón de tamaño normal. Leve derrame pericárdico. Aorta ascendente mide hasta 41 mm de calibre. Arteria subclavia derecha aberrante, como variante anatómica. Ateromatosis aorto-coronaria. Calcificaciones en los planos valvulares aórtico y mitral. Significativa disminución de calibre de las venas yugular interna,subclavia y braquiocefálica izquierdas, con paso filiforme del medio de contraste y desarrollo de circulación colateral en hemitórax izquierdo. Linfonodos mediastínicos e hiliares menores a 10 mm en su diámetro menor. Esqueleto torácico sin lesiones infiltrativas ni traumáticas evidentes.
Impresión: Resolución de las condensaciones pulmonares bilaterales y del derrame pleural bilateral. Dilatación de la aorta ascendente. Signos de trombosis venosa crónica yugular interna, subclavia y braquiocefálica izquierdas. Ateromatosis aorto-coronaria.